INFORME DE TC DE TÓRAX
HALLAZGOS: La masa del lóbulo superior derecho ha aumentado ligeramente de tamaño, actualmente mide 82 x 54 x 49 mm, determina oclusión del bronquio segmentario apical y contacta la pleura mediastínica. Presenta calcificaciones punteadas, y realce irregular tras la administración de contraste. Una adenopatía en el hilio derecho ha aumentado de tamaño, mide 14 versus 11 mm. Adenopatía paratraqueal baja derecha mide 19 versus 11 mm. No observo adenopatías contralaterales. Moderado enfisema pulmonar de predominio paraseptal y en lóbulos superiores. Las opacidades en vidrio esmerilado de lóbulos inferiores se han resuelto, lo que sugiere etiología inflamatoria, no observo nódulos pulmonares a distancia ni signos de linfangitis. Ateroma severo de la aorta torácica con placas de superficie irregular en aorta ascendente. Calcificación coronaria moderada. Corazón de tamaño normal. En imágenes de abdomen superior se observa glándulas suprarrenales indemnes. No hay derrame ni nódulos pleurales. En cuanto a la estructura ósea está no muestra signos de lesiones destructivas, fracturas costales consolidadas a derecha.
IMPRESIÓN: Neoplasia broncogénica del lóbulo superior derecho con adenopatías hiliares y mediastínicas ipsilaterales asociadas, respecto al estudio previo han aumentado de tamaño. No observo evidencia de diseminación a distancia. Moderado enfisema. Ateroma aórtico y coronario.